TC DE TÓRAX
HALLAZGOS: Examen técnicamente adecuado, con buena opacificación de la arteria pulmonar y sus ramas. Defectos de llene en ramas arteriales de la totalidad de los segmentos de ambos pulmones, algunos parcialmente oclusivos. El tronco de la arteria pulmonar y la porción proximal de sus dos ramas principales se observan libres de trombos. Tronco de la arteria pulmonar de 28 mm de diámetro. Leve desviación a izquierda del septo interventricular, con relación VD/VI > 1. Leve ateromatosis cálcica aórtica. No se observan linfonodos mediastínicos aumentados de tamaño. Superficies pleurales y pericardio sin alteraciones. Árbol traqueo-bronquial principal permeable. Pulmones adecuadamente insuflados, sin imágenes de condensación ni nódulos. Finas bandas atelectásicas subsegmentarias bibasales.
IMPRESIÓN: Tromboembolismo pulmonar multisegmentario bilateral, con algunos signos de sobrecarga ventricular derecha.